TOMOGRAFÍA COMPUTADA DE TÓRAX
DESCRIPCIÓN DE HALLAZGOS: Insuficiencia respiratoria aguda, sospecha de infección viral, no se cuenta con exámenes previos. Hallazgos. Examen limitado por artefacto de movimiento respiratorio y adquisición en espiración. Vía aérea principal permeable. Focos de condensación parcheados que comprometen las porciones posteriores de los lóbulos superiores y los lóbulos inferiores, en estos últimos con componente atelectásico. Leve engrosamiento septal liso pulmonar bilateral. No se observa derrame pleural. Leve dilatación del tronco arteria pulmonar, mide 31 mm. Corazón de tamaño normal. Leve derrame pericárdico. No se observaron adenopatías mediastínicas. Sin lesiones óseas de carácter agresivo.
IMPRESIÓN DIAGNÓSTICA: Focos de condensación y atelectasia bilaterales. Leve dilatación de la arteria pulmonar. Leve derrame pericárdico.